Descripción de hallazgos:
Árbol tráqueo-bronquial principal permeable. Tubo endotraqueal a 14 mm de la carina. Pulmones bien insuflados. Han disminuido las opacidades difusas bilaterales en vidrio esmerilado y han evolucionado hacia un patrón reticular con dilatación bronquial y focos de condensación periféricos y peribroncovasculares en los lóbulos superiores y regiones medias. Derrame pleural bilateral leve, de menor cuantía que en examen previo. No se observa neumotórax. Linfonodo hiliar izquierdo de 12 mm de diámetro. Corazón de tamaño en el límite superior de la normalidad. Grandes vasos mediastínicos de trayecto y calibre normal. Algunas calcificaciones parietales aórticas. Vía venosa central yugular derecha con extremo distal en aurícula derecha. Sonda esofágica que llega al duodeno. Puente óseo entre el 6º y 7º arco costal izquierdo. Fractura consolidada del séptimo arco costal derecho. Imagen focal esclerótica de 7 mm en el cuerpo vertebral de T 10 sin cambios.

Impresión:
Patrón parenquimatoso de predominio reticular con condensaciones periféricas que dada sus características sugiere la evolución de un distress respiratorio con posibles focos de neumonia organizada actual. Adenopatía hiliar izquierda. Derrame pleural bilateral leve. Tubo traqueal en posición baja.